TC DE TÓRAX
HALLAZGOS: Examen técnicamente adecuado, con buena opacificación de la arteria pulmonar y sus ramas. No se observan defectos de llene en el árbol arterial pulmonar compatibles con trombos. Tronco de la arteria pulmonar de 27 mm de diámetro. Dificultad en la valoración del tamaño de las cámaras cardíacas debido a artefacto de movimiento, impresionando un aumento de tamaño de las cámaras derechas, con relación VD/VI > 1. Grandes vasos mediastínicos sin alteraciones. No se observan linfonodos mediastínicos aumentados de tamaño. Superficies pleurales y pericardio sin alteraciones. Árbol traqueo-bronquial principal permeable. Han aparecido secreciones en el tercio medio y distal de la tráquea y en el origen del bronquio fuente izquierdo, las cuales se extiende ocluyendo parcialmente el bronquio para la língula y totalmente el bronquio para el lóbulo inferior izquierdo. Pulmones poco insuflados. Persiste, de similar magnitud, el ascenso diafragmático derecho, secundario a megacolon. Se ha resuelto la edad condensación de atelectasia en el lóbulo inferior derecho, persistiendo una atelectasia subsegmentaria. Leve aumento de magnitud de la condensación-atelectasia en el lóbulo inferior izquierdo. Esqueleto torácico sin lesiones traumáticas ni infiltrativas evidentes.
IMPRESIÓN: Examen sin evidencias de tromboembolismo pulmonar. Dudosa dilatación de las cámaras cardíacas derechas. Aparición de secreciones en tráquea distal, bronquio fuente izquierdo y bronquio del lóbulo inferior izquierdo, con leve aumento de la magnitud de la condensación-atelectasia del lóbulo inferior izquierdo. Resolución de la condensación basal derecha, persistiendo una atelectasia subsegmentaria.